Descripción de hallazgos:
Árbol traqueo-bronquial principal permeable. Pulmones adecuadamente insuflados, sin imágenes de condensación. Persisten pequeños nódulos pulmonares bilaterales, los de mayor tamaño de 3 y 4 mm en el segmento basal lateral del lóbulo inferior izquierdo (Imagen 227 y 231). No han aparecido nuevos nódulos. No se identifica derrame pleural. Corazón de tamaño normal. Pericardio sin alteraciones. Grandes vasos mediastínicos de trayecto y calibre normales. No se observa linfonodos mediastínicos aumentados de tamaño. Esqueleto torácico sin lesiones traumáticas ni infiltrativas evidentes. Reservorio de quimioterapia pectoral izquierdo, con extremo distal en vena cava superior.

Impresión diagnóstica:
Control de nódulos pulmonares, sin cambios respecto a estudio previo.